TC DE TÓRAX
HALLAZGOS: Tráquea y bronquios principales permeables. Atelectasia subsegmentaria del segmento medial del lóbulo medio y segmento inferior de la língula. Engrosamiento septal liso bilateral y difuso, de predominio derecho y mayor en las regiones posteriores, asociado a engrosamiento bronquial. Múltiples opacidades centrolobulillares en vidrio esmerilado, predominantemente en los lóbulos inferiores, donde se observan más confluentes formando áreas parcheadas de vidrio esmerilado. Enfisema paraseptal aislado en los lóbulos superiores. No se observa derrame pleural. Corazón de tamaño normal. Pericardio sin alteraciones. Arteria subclavia derecha retroesofágica. Resto de grandes vasos mediastínicos de calibre y trayecto conservado. El tronco de la arteria pulmonar mide 27 mm. Se visualizan linfonodos paratraqueales inferiores derecho, subcarinales, hiliares, paracardiacas, de cadena mamarias y axilares bilaterales aumentados de tamaño. Tiroides aumentada de tamaño de manera difusa, sin nódulos. No se aprecia lesiones óseas destructivas.
IMPRESIÓN: Adenopatías mediastínicas e hiliares sospechoso de un síndrome linfoproliferativo. Signos de edema pulmonar intersticial. Enfisema leve. Bocio tiroideo difuso.